Tomografía computada de tórax

Hallazgos:
Adecuada opacificación de la arteria pulmonar y sus ramas. El tronco de la arteria pulmonar mide 24 mm. No se observa defectos de llene a nivel de la arteria pulmonar y ni de sus ramas. La relación VD-DI es menor a 1. No se observa adenopatías mediastínicas. Silueta cardíaca de tamaño normal. Enfisema centrolobulillar en ambos lóbulos superiores. No observo focos de condensación. Hernia de Bochdalek a derecha.

Impresión:
Examen negativo para tromboembolismo pulmonar . Enfisema centrolobulillar bilateral